INFORME DE TC DE TÓRAX

HALLAZGOS:
Árbol tráqueo-bronquial principal permeable. En el aspecto declive de la tráquea a nivel de los troncos supraaórticos se observa un pequeño nivel hidroaéreo que se moviliza parcialmente en las adquisiciones post tos. Moderado derrame pleural derecho de 10 UH de atenuación, con algunos lóculos en su aspecto supero medial e infero lateral, asociado a engrosamiento y realce de la pleura adyacente. Atelectasias bibasales con mayor compromiso a derecha, sin cambios significativos. Leve ascenso del diafragma izquierdo. Enfisema paraseptal de predominio apical. Pequeña bula apical derecha de 15 mm. Bandas densas lineales en el segmento singular inferior. Pequeño nódulo calcificado de 1,5 mm en el segmento apicoposterio izquierdo, benigno. Grandes vasos mediastínicos de calibre normal. La aorta ascendente mide 30 mm y el tronco de la arteria pulmonar 24 mm. No se observa linfonodos mediastínicos aumentados de tamaño. Corazón de tamaño normal. No se observa derrame pericárdico. Catéter venoso yugular derecho con extremo en vena cava superior. Pequeña colección mediastínica superior derecha residual, que ha disminuido al comparar con examen previo.

IMPRESIÓN:
Moderado derrame pleural derecho, sin cambios significativos con respecto a examen previo, sospechoso de un hemotórax. Atelectasias bibasales de predominio derecho. Leve enfisema pulmonar.